Tomografía computada de tórax
Hallazgos: Artefacto por movimiento respiratorio, que degrada la calidad de imagen. Tráquea y bronquios fuentes permeables. Imagen alargada calcificada en el lumen distal del bronquio del segmento posterior del lóbulo superior derecho compatible con pequeño broncocele. Focos de condensación que comprometen los lóbulos inferiores, en mayor cuantía el izquierdo. Pequeños focos de relleno alveolar en el segmento medial del lóbulo medio. Derrame pleural laminar bilateral, algo mayor a izquierda. No se identifica nódulos pulmonares sospechosos. Grandes vasos mediastínicos permeables y de calibre conservado, con placas de ateroma parietales calcificadas aórticas. Corazón de tamaño normal. Calcificaciones coronarias. No se observa derrame pericárdico. Linfonodos mediastínicos de hasta 9 mm a nivel paratraqueal superior derecho. No se observa adenopatías hiliares ni axilares. Tiroides heterogénea. Sonda enteral avanzada a estómago. Esqueleto torácico sin lesiones destructivas.
Impresión diagnóstica: Focos de condensación de lóbulos inferiores. Derrame pleural laminar bilateral. Ateromatosis aortocoronaria.